Hallazgos:
Árbol tráqueo-bronquial principal permeable. Bronquiectasias en el segmento medial y lateral del lóbulo medio asociado a dos focos de condensación en dichos segmentos. Se observan también otras bronquiectasias en el segmento lingular inferior asociado a pequeño foco de condensación. Grandes vasos mediastínicos de trayecto y calibre normal. No se observan nódulos sospechosos. No se observa derrame pleural. No se observa linfonodos mediastínicos aumentados de tamaño. Corazón de tamaño normal.

Impresión:
Bronquiectasias asociadas a focos de condensación en el lóbulo medio y en la língula.